Tomografía computada de tórax

Hallazgos:
Árbol tráqueo bronquial principal permeable. No se observan imágenes de condensación. Persisten tenues opacidades reticulares pulmonares bilaterales de predominio periférico y de las bases, con escasas bronquielectasias por tracción sin cambios significativos con respecto a estudio previo. Persistencia de nódulos sólidos pulmonares bilaterales, el mayor de hasta 8 mm. en el segmento basal antero-medial izquierdo, destacando disminución de tamaño del nódulo ubicado en el segmento anterior del lóbulo superior izquierdo, que actualmente corresponde a una opacidad alargada de 6 mm. No hay aparición de otros nódulos sospechosos. No se observa derrame pleural ni neumotórax. Corazón de tamaño normal, con calcificaciones coronarias, en anillo mitral y válvula aórtica, sin cambios. Aumento de calibre de la aorta ascendente, hasta 40 mm., sin cambios. Ateromatosis cálcica aórtica y de vasos supraaórticos, sin cambios. Tronco de la arteria pulmonar de calibre normal. No se observa linfonodos mediastínicos aumentados de tamaño. Esqueleto torácico sin evidencias de lesiones traumáticas ni destructivas evidentes.

Impresión:
Nódulos pulmonares bilaterales estables, con disminución de tamaño de uno de ellos. Signos de enfermedad pulmonar difusa con leve fibrosis, sin cambios. Dilatación de la aorta ascendente, sin cambios. Ateromatosis cálcica aórtica, de troncos supraaórticos y de arterias coronarias, sin cambios.